Tomografía computada de tórax
Antecedentes: Síndrome febril, anemia, daño hepático crónico.
Hallazgos: Vía aérea principal permeable. Atelectasia parcial de los lóbulos inferiores. No se observa focos de condensación Engrosamiento septal liso pulmonar bilateral. Leve derrame pleural bilateral mayor a derecha. Grandes vasos mediastínicos permeables y de calibre conservado. Catéter central izquierdo con extremo distal en vena cava superior. Corazón de tamaño conservado. Leve cantidad de líquido pericárdico. No se observa adenopatías. Signos de edema del tejido adiposo subcutáneo en pared torácica. Esqueleto torácico sin lesiones traumáticas o infiltrativas.
Impresión diagnóstica: Derrame pleural bilateral mayor a derecha. Leves signos de edema pulmonar.